Hallazgos:
Como hallazgo principal del estudio encontramos una masa mediastínica mayoritariamente sólida, con algunas áreas necróticas, mide 6 x 5 cm., es infiltrativa, comprometiendo la pared lateral derecha y anterior de la tráquea, rodeando y estenosando la bifurcación del tronco arterial braquio cefálico, y estenosando severamente a la vena cava superior, la cual aparentemente infiltra. La tráquea y los bronquios principales se ven permeables (si bien hay una estenosis traqueal significativa en relación a la masa descrita, donde el lumen alcanza 5 mm.) En el parénquima pulmonar no se visualiza masas, existe una grupo de opacidades en “árbol en brote” agrupadas en la región medial del lóbulo inferior derecho. Corazón y vasos del mediastino de calibre y trayecto normal. No se demostró derrames pleural, ni pericárdicos. No se observa lesiones óseas. En cortes de abdomen superior se advierte glándulas suprarrenales normales.

Impresión:
Voluminosa masa mediastínica que determina infiltración y estenosis de la tráquea, estenosis significativa de trayectos vasculares destacando una estenosis filiforme de la vena cava superior, y acompañada de adenopatías satélites, como principal diagnóstico diferenciales se plantea implante neoplásico secundario. Foco de bronquilolitis del LID.